TC DE TÓRAX

HALLAZGOS:
Tráquea y bronquios principales permeables. Persiste el tubo endotraqueal, con extremo distal a 37 mm de la carina. Persiste el derrame pleural moderado a derecha con densidad de agua, presenta contornos convexos en el lóbulo superior. No se identifica realce patológico de las hojas pleurales. Atelectasia parcial del lóbulo inferior derecho. Bandas atelectásicas en la base pulmonar izquierda y en el lóbulo medio. Disminución significativa de los focos parchados en vidrio esmerilado bilateral, persisten algunos periféricos en lóbulos superiores. Grandes vasos de trayecto y calibre conservado. Corazón de tamaño normal. No se identifica derrame pericárdico. Sonda de alimentación que cursa a través de esófago, con extremo distal en abdomen. Esqueleto torácico visible muestra una fractura por aplastamiento del cuerpo vertebral de D7, con pérdida del alineamiento del muro posterior vertebral. Fracturas costales bilaterales no desplazadas con signos de consolidación en evolución. Catéter central derecho con extremo distal en la unión cavo atrial superior. Pequeño nódulo de 13 mm con densidad de tejido adiposo en el espesor de uno de los músculos escapulares derechos, posiblemente lipoma.

IMPRESIÓN:
Disminución de los focos de condensación y vidrio esmerilado bilaterales. Derrame pleural derecho de moderada cuantía, con algunos signos de loculación. Fractura vertebral dorsal.